Hallazgos:
Aorta torácica de calibre y trayecto conservados en todos sus segmentos. Ateromatosis cálcica leve de la unión sino-tubular, del cayado y de la aorta descendente. No se observa de compromiso ateromatoso cálcico significativo de la aorta ascendente. Tronco de la arteria pulmonar de 23 mm de diámetro. Corazón de tamaño normal. Calcificaciones en válvula aórtica y arterias coronarias. Linfonodos mediastínicos de tamaño normal. Superficies pleurales y pericardio sin alteraciones. Árbol traqueo-bronquial principal permeable. Pulmones adecuadamente insuflados, sin imágenes de condensación ni nódulos sospechosos. Opacidades reticulares subpleurales bilaterales finas, con algunas bronquiolectasias por tracción, principalmente en lóbulo medio y língula. No se observan panal. Mínimo enfisema pulmonar paraseptal. Esqueleto torácico sin lesiones. Signos de daño hepático crónico. Nódulo exofítico hipodenso renal derecho de 38 mm, que puede corresponder a quiste.

Impresión:
Ateromatosis aortocoronaria. Enfermedad pulmonar intersticial leve. Leve enfisema pulmonar. Signos de daño hepático crónico.